Descripción de hallazgos:
Examen técnicamente adecuado, con buena opacificación de la arteria pulmonar y sus ramas. No se observan defectos de llene en el árbol arterial pulmonar compatibles con trombos. Tronco de la arteria pulmonar de calibre normal, mide 25 mm de diámetro. Cámaras cardiacas de tamaño conservado, con relación VD/VI < 1. Grandes vasos mediastínicos sin alteraciones. Placas ateromatosas cálcicas aórticas. No se observan linfonodos mediastínicos aumentados de tamaño. Superficies pleurales y pericardio sin alteraciones. Árbol traqueo-bronquial principal permeable. Pulmones adecuadamente insuflados, sin imágenes de condensación ni nódulos. En el lóbulo pulmonar inferior derecho se observan algunas discretas opacidades con densidad en vidrio esmerilado de naturaleza indeterminada, podrían ser de origen hipoventilatorio. Suturas metálicas esternales continuas y clips metálicos en mediastino.

Impresión diagnóstica:
Examen sin evidencias de tromboembolismo pulmonar.